TC de tórax
Hallazgos: Tráquea y bronquios principales permeables. Vasos mediastínicos de trayecto y calibre normal. Tronco arteria pulmonar mide 25 mm. Aorta y arterias coronarias con escasas calcificaciones parietales. No se observan imágenes de condensación. Nodulo calcificado de 6 mm de diámetro en segmento lateral de lóbulo superior izquerdo que corresponde al nódulo visible en la radiografía. No se observan nódulos de aspecto sospechoso. Leve a moderado enfisema centrolobulillar y paraseptal de predominio apical con presencia de bulas bilaterales, que confluyen a izquierda conformando una lesion de 45 mm de diamtero mayor. En ambas bases pulmonares presentan patrón de atenuación en vidrio esmerilado, parchado, con componente subpleural, de predominio basal y escasas imágenes de retículo. No se observa panalización. No se observa derrame pleural. Adenopatias mediatinicas aumentadas de tamaño en grupos paratraqueales, subaorticos, subcarinales y paraesofagicos entre estos últimos se ubica el de mayor tamaño que alcanza 18 mm de diámetro. Corazón de tamaño normal. No se observa derrame pleural. Esqueleto torácico sin lesiones traumáticas ni destructivas. Columna dorsal con cambios degenerativos.
Impresión: Moderado enfisema paraseptal y centrolobulillar Enfermedad pulmonar intersticial, con predominio de vidrio esmerilado que impresiona en el contexto de una enfemedad intersticial relacionada al tabaco (DIP). Nódulo pulmonar en LSI de aspecto benigno. Ateromatosis aorto coronaria escasa.